TC de tórax

Hallazgos:
Grandes vasos mediastínicos de trayecto y calibre normal. Pequeño foco denso residual en la zona donde se ubicaba el nódulo pulmonar resecado (lóbulo inferior izquierdo). Corchetes metálicos en la periferia del segmento basal anteromedial del lobulo inferior izquierdo. El patrón de atenuación en vidrio esmerilado y retículo intralobulillar, de distribución periférica y basal no presenta variaciones. Enfisema paraseptal y centrolobulillar. Ha aparecido derrame pleural laminar a izquierda. Conglomerado de adenopatías hiliares izquierdas,. Han aumentado de tamaño, alcanzando un diámetro mayor de aproximadamente 5 cm. e invadiendo el lumen del bronquio lingular. Adenopatía hiliar derecha de 1,5 cm (sin cambios).. La adenopatía mediastínica aortopulmonar ha desaparecido. Linfonodos mediastínicos paratraqueales izquierdos aumentados de tamaño, sin cambios. Persiste el linfonodo paratraqueal superior derecho de 1 cm en el eje menor y el linfonodo paraesofágico superior derecho de 8 mm. No se observa derrame pleural. Corazón de tamaño normal.

Impresión:
Aumento de tamaño del conglomerado de adenopatías hiliares izquierdas de aspecto neoplásico, con invasión del bronquio lingular. Adenopatías mediastinicas ipsi y contralaterales a la lesión pulmonar resecada. Adenopatía hiliar derecha. Las alteraciones de aspecto intersticial son compatibles con enfermedad pulmonar asociada a tabaco. Enfisema pulmonar.